Tomografía computada de tórax

Descripción de hallazgos:
Examen técnicamente correcto, con adecuada opacificación de la arteria pulmonar y sus ramas. No se observa defectos de llene en el árbol arterial pulmonar sugerente de trombos. Tronco de la arteria pulmonar mide 18 mm de diámetro. Cámaras cardíacas de tamaño conservado, con relación VD/VI menor a 1. No se observa derrame pericárdico. Árbol traqueo bronquial principal permeable. No se observa focos de condensación ni nódulos sospechosos. Enfisema centrolobulillar leve con algunas bulas de hasta 10 mm. Pleura sin alteraciones. Grandes vasos mediastínicos de calibre y trayecto conservado. Ateromatosis cálcica de aorta, con placa inestable a nivel de aorta descendente. Ateromatosis cálcica de arteria coronaria. No se observa linfonodos mediastínicos aumentados de tamaño. Esqueleto torácico sin lesiones traumáticas ni destructivas.

Impresión diagnóstica:
Examen sin evidencias de tromboembolismo pulmonar. Leve enfisema pulmonar. Ateromatosis cálcica aorto coronaria.